TC de tórax

Hallazgos:
Árbol traqueobronquial principal permeable. Nódulo sólido de 5 mm en la língula, sin cambios. Algunas opacidades lineales y en vidrio esmerilado en el pulmón derecho y mínimo retículo subpleural en lóbulos superiores, sin cambios. Densidades lineales retráctiles apicoposteriores en el lóbulo superior izquierdo, residuales. No se observa nódulos de morfología sospechosa. Han aparecido nódulos centrilobulillares en segmento basal medial de lóbulo inferior derecho, con engrosamiento parietal bronquial subsegmentario y tapones mucosos. Superficies pleurales y pericardio sin alteraciones. Corazón de tamaño normal. Grandes vasos mediastínicos de trayecto y calibre normales. Placas de ateroma calcificadas aortocoronarias. Linfonodos mediastínicos de tamaño normal. Esqueleto torácico sin lesiones destructivas ni infiltrativas evidentes.

Impresión:
Signos de bronquiolitis infecciosa segmentaria basal derecha. Nódulo pulmonar pequeño lingular, sin cambios. Ateromatosis aortocoronaria.